Hallazgos:
Grandes vasos mediastínicos de trayecto y calibre normal. Árbol tráqueo-bronquial amputado en bronquio para lóbulo superior derecho y para lóbulo medio por compresión extrínseca. El bronquio fuente derecho se observa disminuidos} de calibre y de pared engrosada. Atelectasia completa de los lóbulos superior y medio derecho, con presencia de broncograma mucoso. Nódulos en LII, uno de 3 mm subpleural y adosado a cisura oblicua y otro denso de 2 mm, ambos de aspecto benigno. Derrame pleural leve a derecha. Engrosamiento micronodular del intersticio periférico subpleural. Múltiples linfonodos mediastínicos: paratraqueales derecho en conglomerados hasta 9mm, aortopulmonares hasta 6 mm, subcarinales también en conglomerados de hasta 25 mm e hiliares izquierdos hasta 15 mm., algunos calcificados. Adenopatia paraesofágica inferior de 16 mm. Corazón de tamaño normal. Se cuenta con tomografia previa del año 2007, en la cual ya estaban presentes estas adenopatías, algunas de menor tamaño. También ya estaba presente la disminución de calibre del bronquio fuente derecho y el engrosamiento de su pared.

Impresión diagnóstica:
Adenopatías mediastínicas e hiliares multiples, comprimiento estructuras bronquiales. Engrosamiento de la pared del bronquio fuente derecho. Atelectasia lobar media y superior derecha. Considerar la posibilidad de Sarcoidosis.